Hallazgos:
Árbol tráqueo - bronquial principal permeable. Discreta dilatación bronquial en los lóbulos inferiores. No se observa nódulos mayores a 4 mm. En el presente estudio han disminuido de manera significativa las opacidades en vidrio esmerilado bilaterales, prácticamente han desaparecido en los lóbulos superiores y lóbulo medio, persistiendo tenue vidrio esmerilado peribroncovascular en los lóbulos inferiores y lóbulo superior derecho. Pequeño nódulo subpleural del segmento lateral del lóbulo medio de 2 mm. Persiste pequeño nódulo poligonal de 5 mm en la língula. No se observa nódulos sospechosos. No se observa derrame pleural. Corazón de tamaño conservado. Grandes vasos mediastínicos de calibre y trayecto conservado. No se observa adenopatías hiliares ni mediastínicas. No se observa lesiones óseas traumáticas ni destructivas en el esqueleto torácico. Pequeña hernia hiatal por deslizamiento.

Impresión:
Disminución significativa de las opacidades en vidrio esmerilado bilaterales, lo que sugiere que correspondían a un proceso inflamatorio. Pequeña hernia hiatal.